Hallazgos: Vía aérea principal permeable. Bronquiectasias varicosas y cilíndricas perihiliares bilaterales, que predominan en el lóbulo medio y las regiones superiores de los lóbulos inferiores. Tenue patrón en mosaico pulmonar bilateral, con opacidades en vidrio esmerilado difusas bilaterales y áreas hipodensas de pulmón con menor número de estructuras vasculares, que se acentúa levemente en adquisiciones en espiración. No se observa condensaciones ni nódulos pulmonares mayores de 4 mm. Superficies pleurales lisas. No se observa derrame pleural. Corazón de tamaño normal. Grandes vasos del mediastino de calibre normal, permeables. Ateromatosis cálcica aórtica y de vasos supraaórticos. Adenopatía subcarinal de 15 mm. No se observa otras adenopatías mediastinicas. Estructura sacular de 13 mm en situación paraesofágica izquierda, a la altura de la carina, con gas en lumen. Parece corresponder a divertículo esofágico. Hernia hiatal por deslizamiento. Esqueleto torácico sin lesiones traumáticas ni destructivas.
Impresión diagnóstica: Bronquiectasias bilaterales y posible bronquiolitis constrictiva. Adenopatía subcarinal. La imagen sacular con gas paraesofágica media probablemente corresponda a un divertículo esofágico. Hernia hiatal. Ateromatosis aórtica cálcica.